INFORME DE TC DE TÓRAX
DESCRIPCIÓN DE HALLAZGOS: Árbol tráqueo-bronquial principal permeable. Bronquiectasias y bronquiolectasias por tracción asociadas a opacidades reticulares bilaterales, con gradiente ápico-basal, de predominio periférico, de distribución homogénea, con algunas zonas de compromiso peribroncovascular. No se observa panalización como rasgo predominante. Llama la atención que el compromiso antes descrito presenta una interfase neta con el pulmón no comprometido. Leve enfisema paraseptal y centrolobulillar de predominio en lóbulos superiores, asociado a algunas bandas parenquimatosas No observo nódulos pulmonares de aspecto sospechoso. Superficies pleurales y pericardio sin alteraciones. Corazón de tamaño normal. Tronco de la arteria pulmonar de 30 mm. Resto de grandes vasos mediastínicos de trayecto y calibre normal. No observo linfonodos mediastínicos mayores a 10 mm. Esqueleto torácico sin lesiones traumáticas ni destructivas. Pequeña hernia hiatal por deslizamiento Clips quirúrgicos de colecistectomía y cambios quirúrgicos de manga gástrica. Calcificación puntiforme en el seno renal derecho.
IMPRESIÓN DIAGNÓSTICA: Enfermedad pulmonar intersticial difusa con elementos de fibrosis, con patrón sugerente de NSIP fibrosa. Leve enfisema pulmonar. Pequeña hernia hiatal.